TC DE TÓRAX

HALLAZGOS:
Sonda enteral con su extremo distal a nivel intraabdominal. Línea venosa ingresando por vena subclavia derecha con su extremo distal en aurícula derecha. Pulmones escasamente insuflados y artefacto de movimiento lo que disminuye la sensibilidad y especificidad del examen. Se identifican algunos pequeños focos de condensación y de vidrio esmerilado aislados, más acentuados en el lóbulo inferior derecho. Fina banda atelectásica subsegmentaria en la base pulmonar izquierda. Escaso derrame laminar izquierdo. No identifico neumotórax. Corazón de tamaño normal. No identifico derrame pericárdico. Aorta de trayecto y calibre habitual.

IMPRESIÓN:
Pequeños focos aislados de condensación, que en contexto de paciente politraumatizado pudiesen corresponder a pequeños focos de contusión pulmonar o a un proceso inflamatorio-infeccioso inicial.